Informe de TC de tórax

Hallazgos:
Árbol traqueo-bronquial principal permeable. Pulmones sin imágenes de condensación ni nódulos mayores de 3 mm. Banda parenquimatosa densa en lóbulo medio de aspecto residual. Superficies pleurales y pericardio sin alteraciones. Corazón de tamaño normal. Grandes vasos mediastínicos de trayecto y calibre normales. Masa de partes blandas que se extiende por el mediastino medio y posterior contactando y englobando esófago, ambos hilios, mayor a izquierda, tráquea, aorta y grandes vasos mediastínicos, sin un efecto de masa significativo. Presenta un espesor máximo de 22 mm a nivel del arco aórtico y se extiende caudalmente al retroperitoneo. Nódulos hipodensos en musculatura paravertebral bilateral y pectorales de hasta 15 mm a nivel de T1 y nódulos en el plano subcutáneo y dermo-epidérmico bilateral. No se observan linfonodos mediastínicos aumentados de tamaño. Esqueleto torácico sin lesiones traumáticas ni infiltrativas evidentes.

Impresión:
Masa de partes blandas con extensión mediastínica y retroperitoneal asociado a lesiones subcutáneas y musculares posiblemente en contexto de diagnóstico de referencia.